Hallazgos:
Árbol traqueo-bronquial principal permeable. Tubo traqueal a aproximadamente 40 mm de la carina. Foco de condensación-atelectasia basal posterior izquierdo, con broncograma aéreo. Atelectacia basal posterior del lóbulo inferior derecho. Pericardio sin alteraciones. Derrame pleural bilateral, de similar cuantía que en estudio previo. Corazón de tamaño normal. Grandes vasos mediastínicos de trayecto y calibre normales. Placas de ateroma calcificadas aórticas y en arterias coronarias. No se observan linfonodos mediastínicos aumentados de tamaño. Fractura con algunos signos de consolidación ósea del arco anterior de la quinta costilla derecha. Catéteres venosos centrales bilaterales con extremos distales en aurícula derecha. Sonsa enteral con extremo distal en estómago.

Impresión:
Foco de condensación-atelectasia basal posterior izquierdo. Atelectasia basal derecha. Derrame pleural bilateral. Ateromatosis cálcica aórtica y de arterias coronarias.